TOMOGRAFÍA COMPUTADA DE TÓRAX
HALLAZGOS: Árbol traqueo bronquial principal permeable. Traqueocele en el borde postero-lateral derecho en el tercio superior de la tráquea, sin cambios. Persisten múltiples bronquiectasias varicosas y saculares, de mayor predominio en el pulmón derecho en los segmentos basales del lóbulo inferior y hacia el segmento superior del lóbulo superior, este ultimo asociado a disminución de volumen del mismo lóbulo. Tapones mucosos bronquiales bilaterales de mayor cuantía en los segmentos basales derecho. Algunas bronquiectasias tienen la pared gruesa y líquido en su interior que forman niveles. Atelectasia subsegmentaria basal izquierda. En el segmento lateral del lóbulo medio, se observa foco de condensación de base pleural, asociado a pequeñas opacidades en vidrio esmerilado adyacentes, las cuales algunas de ellas se hacen más confluentes, constituyendo pequeñas condensaciones y algunos nódulos con morfología de árbol en brote. Disminución de la atenuación del parénquima en las regiones inferiores que se acentúa con la espiración. No se observa derrame pleural. Grandes vasos mediastínicos de calibre y trayecto normal. Corazón de tamaño normal. No se observa linfonodos mediastínicos aumentados de tamaño. Esqueleto óseo torácico sin lesiones. Hernia hiatal por deslizamiento. Pequeña hernia de Bochdalek a izquierda.
IMPRESIÓN: Foco de condensación y opacidades en vidrio esmerilado en el segmento lateral del lóbulo medio que impresionan en el contexto de un cuadro infeccioso. Bronquiectasias saculares y varicosas bilaterales presentes en exámenes previos, con algunos cambios inflamatorios. Signos de bronquiolitis constrictiva.